Hallazgos: Árbol tráqueo-bronquial principal permeable. Grandes vasos mediastínicos de trayecto y calibre normal. Placa calcificada en el arco aortico y en el origen de la arteria subclavia izquierda. Extensa condensación con broncograma aéreo que compromete el lóbulo superior izquierdo, principalmente al segmento apicoposterior. Se observan también imágenes de relleno alveolar en ambos lobulos inferiores. Derrame pleural leve bilateral. Corazón aumentado de tamaño. Calcificaciones en relación a arterias coronarias. Derrame pericardico laminar.
Impresión diagnóstica: Neumonia multifocal asociada a leve derrame pleural bilateral. Cardiomegalia. Ateromatosis calcica aortica y coronaria.